Tomografía computada de tórax

Descripción de hallazgos:
Arteria pulmonar y sus ramas lobares y segmentarias permeables, de calibre y trayecto conservados, sin imágenes intraluminales sugerentes de trombos. Aorta de trayecto y calibre normales Cavidades aumetadas de tamaño. Pequena calcificación em la válvula mitral. No observo linfonodos mediastinicos aumentados de tamaño. Tráquea y bronquios principales permeables. Engrosamiento septal peribronco vascular, con áreas de vidrio esmerilado en ambos lóbulos superiores, No se observan condensaciones Derrame pleural bibasal No se observa neumotórax.

Impresión diagnóstica:
Exámen sin signos actuales de TEP hasta ramas segmentarias. Signos de congestión pulmonar Cardiomegalia Derrame pleural bibasal